TC de tórax
Descripción de hallazgos: Vía aérea principal permeable. Bronquiectasias varicosas en el lóbulo medio, con atelectasia parcial de éste. No se observa focos de condensación ni nódulos pulmonares de carácter sospechoso. Grandes vasos mediastínicos permeables y de calibre conservado. Placas de ateroma calcificadas parietales aórticas y en los troncos supraaórticos. Corazón de tamaño normal. No se observa derrame pericárdico. Calcificaciones coronarias. No se observa adenopatías. Glándula tiroides aumentada de tamaño, con múltiples nódulos bilaterales y leve extensión al mediastino superior. Reservorio de quimioterapia subcutáneo pectoral izquierdo con extremo distal de catéter en vena braquiocefálica izquierda. Esqueleto torácico sin lesiones de tipo infiltrativo.
Impresión: Sin evidencia de diseminación secundaria. Bronquiectasias del lóbulo medio. Ateromatosis aortocoronaria. Bocio nodular endotorácico.